Informe de TC de tórax
Hallazgos: Árbol tráqueo-bronquial principal permeable y de calibre conservado, sin defectos endoluminales ni salientes de perfil. Grandes vasos mediastínicos de trayecto y calibre normal. Pulmones bien insuflados, sin sombras de condensación ni nódulos. Ni áreas de aumento de la densidad del parénquima pulmonar No se observa derrame pleural ni neumotórax. No se observa linfonodos mediastínicos aumentados de tamaño. Corazón de tamaño normal. No se observa derrame pericardico.
Impresión: Examen sin hallazgos compatibles con lesión traumática torácica.